TC de tórax
Hallazgos: Árbol tráqueo-bronquial principal permeable. Pulmones adecuadamnete insuflados, no se observa imágenes de condensación. Material de sutura y cambios de aspecto postquirúrgico en el lóbulo superior izquierdo. Nódulo de 4 mm en el segmento basal posterior del lóbulo inferior izquierdo, (imagen 208), sin cambios significativos Nódulo de 3 mm en el segmento superior del lóbulo inferior derecho (imagen 117), de menor tamaño respecto a estudio anterior. Superficies pleurales y pericardio sin alteraciones. Corazón de tamaño normal. Grandes vasos mediastínicos de calibre y trayecto normal. Se identifican una arteria bronquial derecha levemente dilatada hasta 3 mm, sin cambios en relación a estudio anterior. Esqueleto torácico sin lesiones traumáticas ni infiltrativas evidentes. Focos de enostosis en algunos cuerpos vertebrales. Reservorio en región superior izquierda del tórax con catéter con extremo distal en vena cava superior.
Impresión: Nódulo pulmonar derecho que ha disminuido de tamaño en relación a estudio anterior. Nódulo indeterminado del lóbulo inferior izquierdo estable.